TC de tórax

Hallazgos:
Árbol tráqueo-bronquial principal permeable. Grandes vasos mediastínicos de trayecto y calibre normal. Pequeñas placas calcificadas en las paredes aórticas. Nódulo pulmonar en lobulo medio de 2,5 mm de diámetro sin cambios. Nódulo de 4 mm de diámetro en el segmento basal posterior del lobulo inferior izquierdo, sin cambios. No se observa derrame pleural. Corazón de tamaño normal.

Impresión:
Control de nódulos pulmonares sin cambios respecto a examen previo